Hallazgos: Se logra adecuado contraste a nivel de arteria pulmonar y ramas segmentarias. No se observan defectos de llene sugerentes de trombos. Arteria pulmonar a nivel de la bifurcación de calibre normal. Cámaras cardiacas de tamaño normal, sin desviación de septo y con relación VD/VI menor a 1. Árbol tráqueo-bronquial principal permeable. Grandes vasos mediastínicos de trayecto y calibre normal. Placas ateromatosas calcificadas en arco aórtico. Origen común del tronco braquiocefálico y arteria carótida izquierda desde la aorta. Pulmones bien insuflados. Se observan múltiples focos de condensación, combinado con focos de atenuación en vidrio esmerilado, de predominio en lóbulos superiores y medio. Derrame pleural bilateral de moderada cuantía. Leve derrame pericárdico. Adenopatías en ventana aortopulmonar y subcarinales, de hasta 11mm. Vía venosa central con extremo distal en vena cava superior.
Impresión: Examen negativo para tromboembolismo pulmonar. Múltiples focos de condensación con predominio en ambos lóbulos superiores y medio. Adenopatías en ventana aortopulmonar y subcarinal. Moderado derrame pleural y minimo derrame pericardico. Ateromatosis cálcica del arco aortico.